TC de tórax
Descripción de hallazgos: Pulmones poco insuflados. Opacidades con aspecto de atelectasias planas en ambas bases pulmonares mayor a derecha. Derrame pleural derecho de moderada cuantía, hay un área de loculación hacia postero medial. Aorta torácica y arteria pulmonar de calibre normal. Corazón de tamaño conservado. Linfonodos aumentados de tamaño en la región subcarinal y paratraqueal inferior. Colaterales venosas por vía retroesternal. Edema generalizado.
Impresión: Derrame pleural derecho con signos de encapsulamiento. Colaterales venosas. Atelectasias bibasales.